Tomografía computada de tórax

Descripción de hallazgos:
Árbol traqueo-bronquial principal permeable. No se observa foco de condensación ni nódulos sospechosos. Atelectasia subsegmentarias bibasales y en lóbulo medio. No se observa derrame pleural ni pericárdico. Corazón de tamaño normal. Grandes vasos mediastínicos de calibre conservado. Mínima ateromatosis aórtica y en origen de arteria subclavia derecha. No se observan linfonodos mediastínicos mayores de 10 mm. En el esqueleto torácico no se observan lesiones óseas destructivas. Cambios degenerativos dorsales. Sonda cursando por esófago con extremo distal en cuerpo gástrico.

Impresión:
Leve ateromatosis aórtica y de arteria subclavia derecha. Resto del examen sin hallazgos patológicos.